TC de tórax
Descripción de hallazgos: Examen técnicamente limitado, con opacificación subóptima de hasta 170 UH de la arteria pulmonar y con moderado artefacto de movimiento respiratorio, especialmente en las bases pulmonares. En estas condiciones no se observa defectos de llene compatibles con trombos en las ramas arteriales pulmonares centrales ni lobares. Tronco de la arteria pulmonar de 34 mm de diámetro. Cámaras cardiacas de tamaño conservado, con relación VD/VI < 1. No se observa derrame pericárdico. Restantes vasos mediastínicos sin alteraciones. No se observan linfonodos mediastínicos aumentados de tamaño. Superficies pleurales y pericardio sin alteraciones. Árbol traqueo-bronquial principal permeable. Ascenso del hemidiafragma derecho. Pulmones parcialmente insuflados, sin imágenes de condensación. Numerosos nódulos pulmonares derechos (imagen 75, 118, 128, 129, 137, 148, 150) e izquierdos (imagen 100, 104, 115, 124, 171) de hasta 5 mm. No se observa nódulos pulmonares sospechosos. Bandas atelectásicas bibasales, de predominio a derecha. Esqueleto torácico sin lesiones traumáticas ni infiltrativas evidentes.
Impresión: Sin evidencia de tromboembolismo pulmonar de las condiciones descritas. Aumento del calibre de la arteria pulmonar. Nódulos pulmonares bilaterales de naturaleza indeterminada. Posible parálisis frénica derecha.